Tomografía computada de tórax
Hallazgos: Arbol traqueobronquial principal permeable. Se observan algunas opacidades lineales en ambos ápices pulmonares, de aspecto residual. No se observan focos de condensación. Enfisema centro-acinar de predominio en lóbulos superiores. No se observa derrame pleural ni neumotórax. No se observan adenopatías mediastínicas. Corazón de tamaño normal. Grandes vasos mediastínicos de calibre conservado, permeables. Ateromatosis calcificada en arco aórtico y aorta descendente.
Impresión diagnóstica: Enfisema pulmonar avanzado.